Descripción de hallazgos:
Se obtiene contraste adecuado de arteria pulmonar y sus ramas hasta nivel segmentario. No se identifican defectos de llene sugerentes de trombo. Tronco de la arteria pulmonar de calibre normal. Corazón de tamaño normal. No se observa foco de condensación pulmonar. No se observa derrame pleural ni evidencia de neumotórax. Tres pequeños nódulos pulmonares sólidos inespecíficos en el lóbulo inferior izquierdo, el mayor de aproximadamente 7 mm de diámetro (imagen 216). Aorta de trayecto y calibre normales. Variante anatómica en el lóbulo superior derecho (cisura accesoria del cayado de la ácigos).

Impresión:
Sin evidencias de tromboembolia pulmonar. Pequeños nódulos pulmonares de naturaleza indeterminada.